TOMOGRAFÍA COMPUTADA DE TÓRAX
Antecedentes clínicos de neumonía migratoria. Observación neumonía organizada. Hallazgos. Tráquea y bronquios permeables. Tapones mucosos bronquiolares bilaterales. Rellene bronquiolar distal ni nódulos centrolobulillares que comprometen ambos lóbulos superiores, inferiores y lóbulo medio. Determinan algunos pequeño focos condensantes. Focos de condensación peribroncovasculares parcheados en segmento del lóbulo medio, língula y segmentos basales de ambos lóbulo inferiores, mayor a izquierda. Los basales evidencian áreas de respeto subpleural. No se observa derrame pleural. Corazón de tamaño normal. Arteria pulmonar de calibre conservado. Aorta de calibre y trayecto normales. Troncos vasculares supraaórticos calibres normales. No se identifican adenopatías en mediastino. No se observan de lesiones óseas destructivas.
IMPRESIÓN: Rellene alveolar y bronquiolar bilateral, que puede corresponder a fenómeno inflamatorio - Infecciosos en evolución. Focos parcheados de condensación peribroncovasculares bibasales, mayor izquierda, que probablemente correspondan a neumonía organizada.